Tomografía computada de tórax

Hallazgos:
Se logra adecuado contraste a nivel de arteria pulmonar y ramas segmentarias. No se observan defectos de llene en el territorio vascular pulmonar. Artefactos de movimiento en relación al lóbulo medio. Arteria pulmonar a nivel de la bifurcación de calibre normal, mide 26mm. Presenta una dilatación sacular en la rama derecha proximal, de aproximadamente 27mm. Cámaras cardiacas de tamaño normal, sin desviación de septo y con relación VD/VI menor a 1. Árbol tráqueo-bronquial principal permeable. Grandes vasos mediastínicos de trayecto y calibre normal. Aterosclerosis aórtica. Pulmones bien insuflados, sin imágenes de condensación ni nódulos. Bandas atelectásicas que comprometen ambos lóbulos inferiores, asociadas a opacidades centrolobulillares que pudiesen corresponder a impactación mucosa en ambos lóbulos inferiores. No se observa derrame pleural. No se observa linfonodos mediastínicos aumentados de tamaño. Pequeña hernia hiatal.

Impresión:
Sin hallazgos de TEP. Bandas atelectásicas bibasales.